Descripción de hallazgos: Árbol traqueo-bronquial principal permeable. Pulmones adecuadamente insuflados, sin imágenes de condensación. Pequeñas atelectasias subsegmentarias en lóbulo medio y lingula. Pequeños nódulos pulmonares, uno sólido en segmento apical del lóbulo superior derecho de 3 mm y otro de 3 mm en segmento posterior del LSD calcificado. Superficies pleurales y pericardio sin alteraciones. Corazón de tamaño normal. Grandes vasos mediastínicos de trayecto y calibre normales. Tronco de arteria pulmonar mide 25 mm. Pequeñas placas ateromatosas calcificadas en aorta torácica descendente, arco aortico, válvula aortica y arteria coronaria descendente anterior. Esofago no distendido, sin alteraciones evidentes por este método. No se observan linfonodos mediastínicos aumentados de tamaño. Esqueleto torácico sin lesiones traumáticas ni infiltrativas evidentes.
Impresión: Nódulo pulmonar del segmento apical del lóbulo superior derecho, de naturaleza indeterminada. Nódulo pulmonar del segmento posterior del lóbulo superior derecho, de naturaleza benigna. Pequeñas atelectasias subsegmentarias en lóbulo medio y lingula. Ateromatosis cálcica de la aorta, válvula aortica y coronaria.